Informe de TC de tórax

Hallazgos:
El lumen del bronquio del lobulo inferior izquierdo se observa ocupado por material hipodenso que posiblemente corresponde a secreciones. Extenso derrame pleural izquierdo loculado, con atelectasia compresiva del parénquima pulmonar adyacente. Condensación global del lobulo inferior izquierdo. En su espesor presenta imágenes redondeadas hipodensas que posiblemente corresponden a abscesos. Condensación periferica en el lobulo inferior derecho. Septos engrosados en la lingula. Grandes vasos mediastínicos de trayecto y calibre normal. Linfonodos mediastinicos subcarinales, paratraqueales y aortopulmonares discretamente aumentados de tamaño. Corazón de tamaño normal.

Impresión diagnóstica:
Hallazgos compatibles con neumonia del lobulo inferior izquierdo y empiema pleural. Ocupación del lumen del bronquio lobar inferior izquierdo, posiblemente por tapón mucoso. No es posible descartar lesión neoplásica subyacente. Se sugiere controlar una vez resuelto el cuadro agudo.